Tomografía computada de tórax

Hallazgos:
Árbol traqueo bronquial principal permeable. Abundante enfisema de distribución preferente para septal y en lóbulo superiores. Nódulo pulmonar de 9 mm en segmento superior de lóbulo inferior izquierdo. No observo focos de condensación, atelectasia pasiva de los segmentos basales posteriores del lóbulo inferior izquierdo. En el mediastino se observa una imagen sugerente de una adenopatía sub carinal, de 12 mm. No observo derrame pericardico. Corazón de tamaño normal.

Impresión:
Moderado enfisema pulmonar. Nódulo pulmonar del lóbulo inferior izquierdo. Adenopatía subcarinal.